TC DE TÓRAX
DESCRIPCIÓN DE HALLAZGOS: Adecuado contraste de la arteria pulmonar y sus ramas, no se observa defectos de llenado que sugieran trombos. Tronco arterial pulmonar de calibre normal. Corazón de tamaño normal, con adecuada relación entre sus cámaras. No se observa derrame pericárdico. Aorta torácica de calibre normal. No se observa derrame pleural. Pequeños nódulos y calcificaciones tiroideas bilaterales. No se identifica adenopatías. Vía aérea principal permeable, Nódulo en el aspecto posterior del lumen de la tráquea superior, posiblemente secreciones. No se observa focos de condensación ni nódulos pulmonares de carácter sospechoso. Bandas atelectásicas en los lóbulos inferiores. Leve enfisema pulmonar paraseptal. Cisura accesoria en el lóbulo superior izquierdo, como variante anatómica. Sin lesiones óseas de carácter agresivo.
IMPRESIÓN: Sin evidencia tromboembolismo pulmonar. Leve enfisema pulmonar. Pequeños nódulos tiroideos.